Tomografía computada de tórax

Hallazgos:
Pulmones bien insuflados. Signos de fibrosis caracterizados por bronquiectasias y bronquiolectasias por tracción, asociado a algunas áreas de vidrio esmerilado, de predominio periférico, peribroncovascular y segmentos basales. Se observan nódulos centrilobulillares de predominio lóbulos inferiores y algunas áreas de mosaico. No se observa panalización. Nódulo de 4 mm en el segmento lingular, sin cambios respecto a TC (2007), de características benignas. No observo derrame pleural. El árbol tráqueo bronquial principal se observa permeable. Las estructuras vasculares mediastínicas son de calibre y trayecto normal. En mediastino e hilios se observa numerosos linfonodos aumentados de tamaño, sin cambios respecto a TC previo. Corazón de tamaño normal. No observo derrame pericárdico.

Impresión diagnóstica:
Enfermedad pulmonar difusa con elementos de fibrosis avanzada, Los signos auxiliares asociados (nodulos centrolobulillares, distribución peribroncovascular, vidrio esmerilado, mosaico), son sugerentes de alveolitis extrínseca. Nódulo pulmonar en el lóbulo lingular, de características benignas.